Hallazgos: Tráquea y bronquios principales permeables. Pulmones bien insuflados, no se observa imágenes de condensación ni nódulos pulmonares sospechosos. Nódulo calcificado de 3 mm en segmento apical del lóbulo superior derecho que retrae la pleura, sin cambios. En el mediastino anterior se observa tejido de forma triangular que capta contraste, de bordes bien definidos ligeramente cóncavos, que no desplaza estructuras adyacentes y respeta los planos adiposo de clivaje con las estructuras contiguas, no presenta áreas quísticas, calcificaciones ni tejido adiposo, de menor tamaño en comparación a examen de 2014. Superficies pleurales y pericardio sin alteraciones. Corazón de tamaño normal. Grandes vasos mediastínicos de trayecto y calibre normal. No se observan linfonodos mediastínicos mayores de 10 mm. No se observa lesiones óseas traumáticas ni destructivas.
Impresión diagnóstica: El tejido descrito en el mediastino anterior impresiona corresponder al timo.